Tomografía computada de tórax
Descripción de hallazgos: Árbol tráqueo-bronquial principal permeable. Aorta ascendente de 31 mm de diámetro, aorta descendente de 23 mm de diámetro, tronco de la arteria pulmonar de 31 mm de diámetro. Todos los valores en rango normal. Arteria subclavia derecha aberrante (variante anatómica). Calcificaciones parietales del arco aórtico. Opacidad pulmonar lineal de aspecto cicatricial en el lóbulo superior izquierdo. Nódulo pulmonar calcificado de 7 mm en el lóbulo medio. Nódulo pulmonar de 3 mm en el lóbulo medio. Superficies pleurales y pericardio sin alteraciones. Linfonodos mediastínicos de tamaño normal. Corazón de tamaño normal. Esqueleto torácico sin lesiones.
Impresión diagnóstica: Cicatrices pulmonares lineales en lóbulo superior izquierdo. Nódulo pulmonar calcificado de naturaleza benigna en el lóbulo medio. Nódulo pulmonar de naturaleza indeterminada en el lóbulo medio.